Hallazgos:
Artefacto por movimiento respiratorio y cardíaco. Adecuado contraste de la arteria pulmonar y sus ramas principales, no se observaron defectos de llenado que sugieran trombos. Tronco de la arteria pulmonar de calibre normal, mide 25 mm. Aorta torácica permeable y de calibre normal. Corazón de tamaño normal, no se observa derrame pericárdico. No se identifica linfonodos mayores de 10 mm ni derrame pleural. Vía aérea principal permeable. Extensos focos de condensación y vidrio esmerilado, peribroncovasculares y especialmente periféricos, comprometen todos los lóbulos pulmonares, predominando en las regiones inferiores. Sin lesiones óseas de carácter agresivo. Disminución difusa de la densidad hepática, compatible con esteatosis.

Impresión diagnóstica:
Extensa neumonía multifocal con patrón altamente sugerente de Covid 19. Sin evidencias de tromboembolismo pulmonar.